TC de tórax
Hallazgos: Árbol traqueo-bronquial principal permeable. Pulmones adecuadamente insuflados, no se observa condensación. Pequeño nódulo pulmonar en vidrio esmerilado en el segmento apical del lóbulo superior derecho de 4 mm (imagen 88), posiblemente inflamatorio. No se observa otros nódulos mayores de 5 mm. Banda parenquimatosa cicatricial posterior en el lóbulo superior derecho. Superficies pleurales y pericardio sin alteraciones. Corazón de tamaño normal. Grandes vasos mediastínicos de trayecto calibre normal. Ateromatosis aórtica. No se observa linfonodos aumentado de tamaño. Esqueleto torácico sin lesiones de aspecto agresivo. Dilatación de vía biliar, que mide hasta 12 mm en el colédoco y quiste en cuerpo pancreático de 6 mm, sin cambios con respecto a estudio previo.
Impresión: Ateromatosis aórtica. Dilatación de vía biliar y pequeña lesión quística en el cuerpo pancreático, sin cambios con respecto estudio previo.